TC de tórax

Descripción de hallazgos:
Árbol traqueo-bronquial principal permeable, con discreto engrosamiento difuso de las paredes bronquiales. Pulmones sin imágenes de condensación ni nódulos mayores de 5 mm. Tenues opacidades nodulares centrolobulillares periféricas mal definidas en los lóbulos superiores. Leve enfisema paraseptal. Superficies pleurales y pericardio sin alteraciones. Corazón de tamaño normal. Grandes vasos mediastínicos de trayecto y calibre normales. No se observa linfonodos mediastínicos aumentados de tamaño. Esqueleto torácico sin lesiones destructivas ni infiltrativas evidentes. Imagen de aspecto quístico de 10 mm en la cola pancreática.

Impresión:
Signos de bronquiolitis respiratoria asociada a hábito tabáquico. Leve enfisema pulmonar. Quiste pancreático.